TOMOGRAFÍA COMPUTADA DE TÓRAX
DESCRIPCIÓN DE HALLAZGOS: Tráquea y bronquios permeables. En el territorio vascular pulmonar no se observan defectos de llene que sugieran trombos. El tronco de la arteria pulmonar de calibre conservado, mide 24 mm. Corazón de tamaño normal. La relación VD - VI es menor de 1. No se observan trombos intracavitarios. Leve cantidad de derrame pericárdico. Aorta torácica trayecto y calibre conservado. No se observan adenopatías hiliares o mediastínicas. No se observan focos de condensación o nódulos mayores de 3 mm. Banda atelectásicas subsegmentarias en los lóbulos inferiores. Área de menor densidad en el parénquima pulmonar que puede corresponder a atrapamiento aéreo. No se observa derrame pleural. Estructura ósea sin lesiones destructivas o infiltrativas.
IMPRESIÓN: Examen sin hallazgos sugerentes tromboembolismo pulmonar. Signos que sugieren una obstrucción de la vía aérea distal. Leve derrame pericárdico.